Informe de TC de tórax
Hallazgos: Arteria pulmonar adecuadamente contrastada, de calibre normal. No se observan defectos de llenado sugerentes de tromboembolismo pulmonar. Aorta permeable, de calibre normal. Corazón de tamaño normal, sin signos de sobrecarga de cavidades derechas. No se observa adenopatías mediastínicas. Tráquea y bronquios principales permeables. Pulmones bien insuflados. No se observan focos de condensación ni masas pulmonares. No se observa derrame pleural. Pequeñas bandas atelectásicas subsegmentarias bibasales.
Impresión: Examen sin signos de tromboembolismo pulmonar.